TOMOGRAFÍA COMPUTADA DE TÓRAX

HALLAZGOS:
Aorta de trayecto y calibre habitual. No se observan engrosamientos parietales espontaneamente hiperdensos sugerentes de hematomas intramurales, flaps de disección ni extravasación del medio de contraste extraluminal. La arteria celíaca y sus ramas, mesentérica superior e inferior y arterias renales se encuentran permeables, sin signos de disección. Corazón de tamaño normal. No se observa derrame pleural.

IMPRESIÓN DIAGNÓSTICA:
Examen negativo para disección aórtica y sus principales ramas.